Tomografía computada de tórax
Hallazgos: Árbol tráqueo-bronquial principal permeable. Parénquima pulmonar sin imágenes de condensación. Nódulo de 2 mm en el LSI sin cambios. Grandes vasos mediastínicos de trayecto y calibre normal. Ateromatosis cálcica de cayado aórtico y aorta descendente. No se observa linfonodos mediastínicos aumentados de tamaño. Corazón de tamaño normal. Superficies pleurales y pericardica sin alteraciones. No se observa derrame pleural. Esqueleto torácico sin alteraciones.
Impresión diagnóstica: Examen sin cambios al compara con estudios previos.